TOMOGRAFÍA COMPUTADA DE TÓRAX
ANTECEDENTES: Derrame pleural asociado a cáncer pulmonar.
HALLAZGOS: Tráquea y bronquios fuentes permeables. Gran masa sólida extrapulmonar de realce heterogéneo y contorno lobulado, que compromete gran parte del hemitórax posterior derecho, impresiona de origen pleural, mide aproximadamente 11 x 9 x 13 cm,presenta áreas hipodensas, posiblemente necróticas y se acompaña de engrosamiento nodular pleural difuso a derecha, el nódulo de mayor tamaño mide 26 mm en la cisura menor. Imagen reticulares subpleurales bilaterales asociadas a algunas bronquiolectasias por tracción y vidrio esmerilado, sin panalización. No se identifica nódulos sospechosos pulmonares. Derrame pleural laminar bilateral. Grandes vasos mediastínicos permeables y de calibre conservado. Placas de ateromas calcificadas parietales aórticas. Corazón de tamaño normal, no se observa derrame pericárdico. Linfonodos paratraqueales superiores e inferiores derechos e hiliares derechos levemente aumentados de tamaño hasta 11 mm. Pequeña adenopatía en cadena mamaria interna derecha de 5 mm. Esqueleto torácico sin lesiones infiltrativas.
IMPRESIÓN: Gran masa y engrosamiento nodular pleurales derechos, de aspecto neoplásico. Pequeñas adenopatías hiliares y mediastínicas derechas. Ateromatosis aórtica. Derrame pleural laminar bilateral.